TC de tórax

Hallazgos:
Árbol tráqueo bronquial principal permeable. No se observa imágenes de condensación ni nódulos sospechosos. Bandas atelectásicas subsegmentarias en lóbulo medio, segmento superior del lóbulo inferior derecho y língula. Superficies pleurales y pericardio sin alteraciones. Cámaras cardíacas de tamaño normal. Calcificaciones coronarias y de la válvula mitral. Vasos mediastínicos de calibre y trayecto normales. No se observa linfonodos mediastínicos aumentados de tamaño. Múltiples lesiones líticas óseas compatibles con diagnóstico de referencia.

Impresión diagnóstica:
Múltiples lesiones líticas óseas compatibles con diagnóstico de referencia. Ateromatosis coronaria. Bandas atelectásicas bilaterales.